DESCRIPCIÓN DE HALLAZGOS:
Vía aérea central principal permeable. No se identifican focos de condensación ni nódulos sospechosos mayores de 5 mm. Bandas atelectásicas subsegmentarias bilaterales, mayores en ambos lóbulos inferiores. Incidentalmente se observan defectos de llene en el árbol arterial pulmonar de las ramas para lóbulo medio y segmento superior del lóbulo inferior derecho. Corazón de tamaño normal. Adecuada relación VD / VI. Tronco la arteria pulmonar de 28mm. Pericardio fino, sin alteraciones. No se observa derrame pleural significativo. Grandes vasos mediastínicos de calibre conservado. Como variante anatómica la AC común izquierda nace del tronco arterioso braquiocefálico. Tenues placas ateromatosas hipodensas con algunas calcificaciones en arco y aorta descendente. No se identifican adenopatías mediastínicas. Esqueleto torácico sin lesiones agresivas evidentes.

IMPRESIÓN DIAGNÓSTICA:
Tromboembolismo pulmonar segmentario derecho de aspecto reciente, sin signos de sobrecarga ventricular derecha. Ateromatosis aórtica. Atelectasias bibasales.